Hallazgos:
Aorta torácica de calibre conservado en todos sus segmentos, no se identifican imágenes sugerentes de disección o hematomas intramurales. El resto de los grandes vasos mediastínicos son de trayecto y calibre habitual. Corazón de tamaño normal, no se observa derrame pericárdico. Árbol traqueobronquial principal permeable. Pulmones adecuadamente insuflados, no se observan focos de condensación, áreas de vidrio esmerilado o nódulos pulmonares sospechosos. Superficies pleurales sin alteraciones. No se observan linfonodos mediastínicos aumentados de tamaño. Esqueleto torácico sin lesiones de aspecto agresivo.

Impresión:
Estudio de aorta sin hallazgos de significado patológico.